TC de tórax
Descripción de hallazgos: Se obtiene contraste adecuado de la arteria pulmonar y sus ramas, hasta nivel segmentario. El tronco de la arteria pulmonar se observa de calibre normal. Defecto de llene de la rama del segmento basal anterior del LID. Se asocia a una banda parenquimatosa compatible con atelectasia subsegmentaria. Corazón de tamaño normal. Relación VD/VI menor a 1. Numerosos nodulos pulmonares bilaterales de hasta 1 cm de diámetro. Árbol tráqueo-bronquial principal permeable. No se observa derrame pleural. No se observa linfonodos mediastínicos aumentados de tamaño. Numerosas lesiones nodulares hipodensas en el hígado, compatibles con metástasis.
Impresión diagnóstica: Imagen compatible con tromboembolismo segmentario. No se observa signos de sobrecarga del VD. Nódulos pulmonares y hepáticos, compatibles con metástasis.